Informe de TC de tórax
Hallazgos: Árbol tráqueo-bronquial principal permeable. Pulmones adecuadamente insuflados, sin imágenes de condensación ni nódulos de carácter sospechoso. Tenues opacidades en vidrio esmerilado en los segmentos basales posteriores de los lóbulos inferiores, algo mayor a izquierda, que persisten en adquisición en prono. Superficies pleurales y pericardio sin alteraciones. Corazón de tamaño normal. Grandes vasos mediastínicos de trayecto y calibre normales. No se observa linfonodos mediastínicos aumentados de tamaño. Esqueleto torácico sin lesiones infiltrativas, hundimiento de la cortical externa del cuarto arco costal anterior derecho, posiblemente secuelar traumático. Glándula tiroides aumentada de tamaño, con nódulos bilaterales, el de mayor tamaño a izquierda.
Impresión: Tenue vidrio esmerilado pulmonar bibasal, mayor a izquierda, inespecífico, pudiera ser de origen inflamatorio. Bocio nodular.